TC de tórax

Descripción de hallazgos:
Árbol traqueobronquial principal permeable. Escasas secreciones traqueales. No se observan focos de condensación ni nódulos pulmonares sospechosos. Nódulos calcificados en el lóbulo superior derecho, benignos. Derrame pleural leve derecho y laminar izquierdo. Grandes vasos mediastínicos de calibre habitual. Vena yugular derecha de menor calibre, podría corresponder a trombosis crónica. Corazón de tamaño normal, derrame pericárdico leve. No se observa linfonodos mediastínicos aumentados de tamaño. Esqueleto óseo sin lesiones de aspecto agresivo.

Impresión:
Derrame pericárdico leve. Derrame pleural derecho leve y laminar izquierdo.